TC DE TÓRAX
HALLAZGOS: Vía aérea principal permeable. Enfisema paraseptal y centrolobulillar bilateral, de predominio en los lóbulos superiores. Respecto a examen previo, practicamente ha desaparecido el foco de condensación del segmento basal anteromedial del lóbulo inferior izquierdo, persistiendo algunas imágnes lineales irregulares y escasas opacidades en vidrio esmerilado. No se observa derrame pleural ni neumotórax. Grandes vasos mediastínicos de trayecto y calibre normales, con algunas placas de ateromas parcialmente calcificadas parietales aórticas. Corazón de tamaño normal. Linfonodos periesofágicos e hiliares izquierdos de hasta 7 mm. Pequeña hernia diafragmática posterior izquierda, con contenido adiposo. Imagen quística renal izquierda de 9 mm. Cálculo de 26 mm en el lumen de la vesícula biliar.
IMPRESIÓN: Control de neumonia del lóbulo inferior izquierdo con significativa disminución del compromiso parenquimatoso. Enfisema pulmonar. Linfonodos periesofágicos e hiliares izquierdos levemente aumentados de tamaño. Colelitiasis.